Tomografía computada de tórax

Descripción de hallazgos:
Examen técnicamente limitado por artefacto de movimiento y adquirido en espiración. En estas condiciones: Árbol traqueo-bronquial principal permeable. Atelectasias bibasales subsegmentarias. no se aprecia imágenes de condensación ni nódulos sospechosos. Placas pleurales parcialmente calcificadas distribuidas en la superficie diafragmática derecha, en regiones posteriores bilaterales (5ta a 7ma a derecha y 6ta a 10ma izquierdas) y región anterior derecha entre la 3ra y 5ta costilla. No se identifica derrame pleural. Corazón impresiona de tamaño en el límite alto de la normalidad. Pericardio sin alteraciones. Grandes vasos mediastínicos de trayecto y calibre normales. Ateromatosis cálcica aórtica. No se observan linfonodos mediastínicos aumentados de tamaño. Cambios degenerativos multisegmentarios de la columna dorsal. No se aprecian lesiones destructivas del esqueleto torácico visible. Hernia hiatal por deslizamiento.

Impresión:
Hallazgos compatibles con enfermedad pleural por asbesto. Ateromatosis aórtica. Hernia hiatal